TC de tórax
Hallazgos: Vía aérea principal permeable. Ya no es visible el nódulo en vidrio esmerilado del LSD que se controla. Retículo periférico bilateral de predominio basal y posterior, asociado a bronquiolectasias por tracción y opacidades en vidrio esmerilado, sin cambios. No se observa focos de condensación ni han aparecido nódulos sospechosos. No se observa derrame pleural ni pericárdico. Suturas en la región subpleural posterior del LSD y superior del LID Corazón de tamaño normal. Grandes vasos mediastínicos de calibre normal. El tronco de la arteria pulmonar mide 28 mm. No se identifica linfonodos mediastínicos mayores de 10 mm. No se observan lesiones óseas traumáticas ni destructivas en esqueleto torácico. Clips quirúrgicos de colecistectomía.
Impresión: Enfermedad pulmonar intersticial difusa con escasos elementos de fibrosis, estable. Resolución del nódulo subsólido en LSD.